Hallazgos: Examen técnicamente adecuado, con buena opacificación de la arteria pulmonar y sus ramas. Se observa defectos de llene y dilatación de rama subsegmentaria basal lateral del lóbulo inferior derecho y de arteria pulmonar izquierda con extensión a rama del segmento ápico posterior del lóbulo superior izquierdo, compatibles con trombos. Tronco de la arteria pulmonar, mide 19 mm de diámetro. Cámaras cardíacas de tamaño conservado, con relación VD/VI menor a 1. Signos de revascularización miocárdica; los by-pass de desde la aorta ascendente y desde la arteria mamaria izquierda a las arterias coronarias impresionan permeables. Restantes vasos mediastínicos permeables y de calibre conservado. Placas de ateroma parietales aórticas de predominio hipodenso, con una placa de superficie irregular en aorta ascendente distal. No se observa linfonodos mediastínicos aumentados de tamaño. Derrame pleural bilateral, leve a derecha y moderado a izquierda, asociado a atelectasia del lóbulo inferior izquierdo. Severo derrame pericárdico, con densidad de agua, con un bolsillo que se extiende hacia mediastino superior a través de la pericardiotomía. No se identifica colecciones delimitadas ni cambios inflamatorios en relación al tejido adiposo mediastínico. Cambios postquirúrgicos de esternotomía media, sin áreas de osteólisis y con adecuado alineamiento de las asas de alambre. Árbol tráqueo-bronquial principal permeable. No se identifica imágenes de condensación ni nódulos mayores de 4 mm. Discreto engrosamiento septal y del intersticio axial del pulmón derecho. Esqueleto torácico sin alteraciones.
Impresión: Tromboembolismo pulmonar agudo lobar izquierdo con extensión a rama segmentaria ápico-posterior del LSI y de rama subsegmentaria basal derecha, sin signos de sobrecarga ventricular derecha. Moderado a severo derrame pericárdico. Derrame pleural bilateral, leve a derecha y moderado a izquierda. Ateromatosis aortocoronaria, con signos de revascularización miocárdica y placa de aspecto vulnerable en aorta ascendente distal.